Descripción de hallazgos: Traquea y bronquios permeables, de calibre conservado. Leve derrame pleural bilateral, asimétrico asociado a condensación atelectásica en ambos lóbulos inferiores. Dos pequeños focos de aumento de densidad en vidrio esmerilado periférico en el lóbulo medio, inespecífico. No se observan nódulos pulmonares mayores de 3 mm. La aorta ascendente mide 40 mm. y la descendente 32 mm. El tronco de la arteria pulmonar principal mide 33 mm. Corazón de tamaño normal. Pericardio sin alteraciones. Linfonodos hiliares y mediastínicos normales.
Impresión: Leve derrame pleural bilateral asociado a condensación atelectásica en los lóbulos inferiores. Pequeños focos en vidrio esmerilado en el lóbulo medio, inespecífico, posiblemente inflamatorios. Aumento de calibre del tronco de la arteria pulmonar.